Informe de TC de tórax

Antecedentes clínicos:
Anemia moderada en estudio. Sospecha secundaria neoplasia.

Hallazgos:
Vía aérea central principal permeable. Escasas secreciones traqueales adheridas a la pared. Pequeñas bronquiectasias en el segmento basal medial del lóbulo inferior derecho. No identifico focos de condensación ni nódulos pulmonares sospechosos. Leve derrame pleural derecho y laminar izquierdo, con atelectasias subsegmentarias en base pulmonar derecha y leve engrosamiento liso de los septos. Corazón de tamaño normal. Leve derrame pericárdico. Calcificaciones en vasos coronarios. Grandes vasos mediastínicos de calibre y trayecto conservados, con placas parietales calcificadas en el arco aórtico, aorta descendente y en troncos vasculares supraaórticos. No identifico adenopatías mediastínicas ni hiliares. Esqueleto torácico sin lesiones agresivas evidentes. Moderados cambios degenerativos de la columna dorsal.

Impresión:
Bronquiectasias en lóbulo inferior derecho. Leve derrame pleural bilateral y pericárdico. Ateromatosis aórtica, coronaria y de vasos supraaórticos.